TC DE TÓRAX
HALLAZGOS: Examen técnicamente limitado por artefacto de movimiento respiratorio. Árbol traqueo bronquial principal permeable. No se observa foco de condensación. Nódulos pulmonares sólidos en el LSI (imágenes 51, 99, 145), siendo el mayor de ellos de 6 mm. Atelectasias subsegmentarias en los aspectos posteriores de ambos lóbulos inferiores. Derrame pleural bilateral moderado, mayor a derecha, este último con contornos convexos hacia el lóbulo superior. Pericardio sin alteraciones. Corazón de tamaño normal. Grandes vasos mediastínicos de trayecto y calibre conservados, el tronco de la arteria pulmonar mide 25mm. Ateromatosis de vasos supraaórticos, aorta y circulación coronaria. Imagen nodular en mediastino medio paratraqueal inferior derecha, con densidad de liquido, que impresiona corresponder a receso pericárdico. No se observa adenopatías. Esqueleto óseo sin lesiones infiltrativas. Secuelas de fracturas costales anteriores izquierdas.
IMPRESIÓN: Derrame pleural bilateral moderado, mayor a derecha, este último con algunos signos de loculación. Nódulos pulmonares izquierdos, de naturaleza indeterminada. Ateromatosis de vasos supraaórticos y aortocoronaria.